TC DE TÓRAX
HALLAZGOS: Examen técnicamente adecuado, con buena opacificación de la arteria pulmonar y sus ramas. No se observa defectos de llene en el árbol arterial pulmonar compatibles con trombos. Leve aumento del diámetro del tronco de la arteria pulmonar, mide 29 mm. Cámaras cardiacas de tamaño conservado, con relación VD/VI < 1. Calcificaciones coronarias y en el plano valvular mitral, sin cambios. Ateromatosis aórtica de los vasos supraaórticos. Adenopatías paratraqueales inferiores derechas, subcarinales e hiliares de hasta 13 mm, sin variación significativa. Árbol traqueo-bronquial principal permeable. Consolidación de las opacidades en vidrio esmerilado bilaterales, de predominio en lóbulos superiores. Se mantienen sin variación significativa las atelectasias pasivas en ambos lóbulos inferiores. Leve aumento del derrame pleural bilateral, de moderada cuantía, el cual presenta signos de loculación a derecha. Se mantiene el catéter central periférico derecho, con extremo distal en vena cava superior. Se ha instalado una sonda de alimentación, con extremo distal en estómago. El resto del estudio no muestra otros hallazgos de relevancia que consignar.
IMPRESIÓN: Examen sin hallazgos sugerentes de tromboembolismo pulmonar. Hallazgos altamente sugerentes de neumonía COVID-19, con consolidación de los focos en vidrio esmerilado. Leve aumento de derrame pleural bilateral moderado, con signos de loculación a derecha. Resto del estudio sin cambios significativos.